TC de tórax

Hallazgos:
Examen con insuficiente opacificación de la arteria pulmonar y sus ramas. En estas condiciones, no identifico defectos de llene en el árbol arterial pulmonar central compatibles con trombos. Tronco de la arteria pulmonar de 31 mm. Aorta y troncos supraaórticos de calibre normal, con ateromatosis. Corazón de tamaño normal. Ateromatosis coronaria. Leve derrame pericárdico. Adenopatías hiliares bilaterales, paratraqueales inferiores izquierdas y subórtica de hasta 18 mm. No se observa derrame pleural ni neumotórax. Vía aérea central permeable. Leve ascenso de la cúpula frénica izquierda. Vidrio esmerilado en todos los lóbulos pulmonares de predominio periférico, mayor en lóbulo superior izquierdo y con patrón en empedrado. Se asocia a focos de condensación en lóbulos superiores e inferiores y a bandas parenquimatosas. Compromiso pulmonar estimado de forma visual en aproximadamente 50 - 75%. Nódulo subpleural en segmento lingular inferior de 10 mm (imagen 235). Esqueleto torácico sin lesiones de aspecto agresivo. Divertículos en las porciones visibles del colon descendente, sin signos de complicación.

Impresión:
Examen sin evidencias de tromboembolismo pulmonar, en las condiciones descritas. Neumonía multifocal con patrón altamente sugerente de COVID-19. Adenopatías mediastínicas izquierdas e hiliares bilaterales. Leve derrame pericardico. Ateromatosis aortocoronaria. Leve dilatación del tronco arteria pulmonar. Nódulo lingular, de naturaleza indeterminada.